Informe de TC de tórax
Hallazgos: Vía aérea principal permeable. No se observan focos de condensación. Tenue patrón de atenuación en mosaico pulmonar bilateral, inespecífico. No se observa derrame pleural. Grandes vasos mediastínicos de calibre normal. Corazón de tamaño normal. Calcificaciones en arterias coronarias. No se observan linfonodos mediastínicos aumentados de tamaño.
Impresión: Ateromatosis cálcica de arterias coronarias.